TC DE TÓRAX

HALLAZGOS:
Adecuado contraste de arteria pulmonar y ramas principales. No se observa defecto de llene sugerentes de trombos. Tronco de la arteria pulmonar de calibre normal. Corazón de tamaño normal, con un relación VD-VI menor a 1. Aorta torácica de calibre conservado. Linfonodos mediastínicos paratraqueales inferiores bilaterales y prevasculares levemente aumentados de tamaño. Vía aérea principal permeable. Ascenso del hemidiafragma derecho. No se observa focos de condensación. Fenómenos atelectásicos en los lóbulos inferiores. Derrame pleural laminar izquierdo. No se observa neumotórax. Hepatoesplenomegalia.

IMPRESIÓN:
Examen sin evidencias de tromboembolismo pulmonar. Hepatoesplenomegalia.